Informe de TC de tórax
Hallazgos: Árbol tráqueo-bronquial principal permeable. Densidades reticulares subpleurales bilaterales asociadas a bronquiolectasias por tracción y leve panalización, con discreto gradiente apico basal. Sin condensaciones ni nódulos pulmonares sospechosos. No se observa derrame pleural. No se observa linfonodos mediastínicos aumentados de tamaño. Corazón de tamaño normal. Grandes vasos mediastínicos de trayecto y calibre normal. Placas de ateroma calcificadas en aorta y coronarias.
Impresión diagnóstica: Signos de enfermedad pulmonar difusa fibrosante, con patrón consistente con UIP. Ateromatosis aórtica y de arterias coronarias.